Descripción de hallazgos:
Arbol traqueo-bronquial principal permeable. Tenues nódulos centrolobulillares en el segmento superior y basal posterior del lóbulo inferior derecho, inespecíficos. Bandas atelectásicas subsegmentarias en los segmentos posteriores del lóbulo inferior izquierdo. No se observan imágenes de condensación. Nódulo pulmonar calcificado de 4 mm en el segmento basal posterior del lóbulo inferior derecho. Quiste pulmonar enfisematoso de 16 mm en el segmento anterior del lóbulo superior derecho. Corazón de tamaño normal. No se observa derrame pericárdico. Grandes vasos mediastínicos son de trayecto y calibre normales. Se observan linfonodos mediastínicos aumentados de tamaño. No se observa derrame pleural. Fracturas costales 5° y 6° izquierdas, en vías de consolidación. Adenopatías axilares bilaterales, de mayor tamaño a izquierda, de hasta 14 mm en el diámetro menor. Linfonodos cervical inferior derecho levemente aumentado de tamaño.

Impresión:
Adenopatías axilares, de mayor tamaño a izquierda. Opacidades centrolobulillares en lóbulo inferior derecho, de posible origen inflamatorio. Fracturas costales en 5° y 6° costilla izquierdas.